Tomografía computada de tórax

Hallazgos:
No se observan defectos de llene en el árbol arterial pulmonar compatibles con trombos. Tronco de la arteria pulmonar mide 23 mm. de diámetro. Cámaras cardíacas de tamaño conservado con relación VD/VI menor a 1. Grandes vasos mediastínicos sin alteraciones. No se observan linfonodos mediastínicos aumentados de tamaño. Superficies pleurales y pericardio sin alteraciones. Árbol tráqueo bronquial principal permeable. No se observan imágenes de condensación. Nódulo pulmonar sólido de 7 mm. en el lóbulo superior izquierdo (imagen 177),en el lóbulo inferior izquierdo se observan tres nódulos sólidos, de 8 mm. (imagen 240), 7 mm. (imagen 247) y 5 mm. (imagen 288). No se observan otros nódulos. Algunas bandas atelectásicas bibasales. Esqueleto torácico sin lesiones óseas traumáticas ni destructivas, espondilosis dorsal y calcificación del ligamento anterior.

Impresión diagnóstica:
Examen sin hallazgos sugerentes de tromboembolismo pulmonar. Nódulos sólidos pulmonares izquierdos, de aspecto indeterminado.